Informe de TC de tórax
Descripción de hallazgos: Tráquea y bronquios principales permeables. Enfermedad pulmonar difusa caracterizada por bronquiolectasias y bronquiectasias por tracción y retículo bilateral más de distribución periférica, esto se acompaña de áreas de panalización en las regiones anteriores de los lóbulos superiores. Leve enfisema pulmonar paraseptal. No se observa condensaciones ni nódulos de morfología sospechosa. Superficie pleural lisa, sin derrame. Grandes vasos mediastínicos permeables. Arco aórtico a derecha, con arteria subclavia izquierda aberrante. La aorta desde el arco distal hasta la primera porción de aorta descendente está dilatada, con un diámetro máximo de 55 mm, medido a la altura del origen de la arteria pulmonar izquierda. También se observa dilatación de la aorta infrarrenal. Placas de ateroma parcialmente calcificadas parietales aórticas y en los troncos supraaórticos. Tronco arterial pulmonar de calibre normal. Corazón de tamaño normal, calcificaciones en arterias coronarias. No se observa derrame pericárdico. Linfonodos mediastínicos e hiliares de tamaño normal. Sin lesiones óseas destructivas.
Impresión: Enfisema y fibrosis pulmonar, con patrón concordante con UIP. El compromiso de la región anterior de los lóbulos superiores hace considerar causas secundarias. Dilatación de aorta descendente, según lo descrito. Arco aórtico a derecha. Ateromatosis aortocoronaria.